Tomografía computada de tórax

Antecedentes clínicos:
Insuficiencia respiratoria. Insuficiencia cardíaca versus hemorragia alveolar. Daño hepático crónico.

Hallazgos:
Tráquea y bronquios permeables. Extensas opacidades de relleno alveolar bilaterales de predominio central, mayores en el pulmón derecho. Leve engrosamiento septal basal y apical. Paredes bronquiales de grosor conservado. Mínimo derrame pleural izquierdo. Corazón se observa aumentado de tamaño. Calcificaciones en el anillo de la válvula mitral y algunas calcificaciones en la válvula aórtica. Aorta torácica trayecto y calibre conservado. Aumento de calibre del tronco de la arteria pulmonar, mide 35 mm. Placas de ateroma en la pared aórtica y arterias coronarias. Linfonodos mediastínicos levemente aumentados de tamaño, posiblemente reactivos, miden hasta 16 mm. Signos daño hepático crónico e hipertensión portal.

Impresión diagnóstica:
Extensas opacidades de relleno alveolar bilateral, de predominio central y sin imágenes categóricas de edema intersticial. Puede corresponder a una hemorragia alveolar o edema parcialmente tratado. El contexto de una cardiopatía conocida hace más probable un edema. Cardiomegalia y signos de hipertensión pulmonar. Se sugiere control.